Hallazgos: Vía aérea principal permeable. Pulmones adecuadamente insuflados, sin focos de condensación ni nódulos. Superficies pleurales y pericardio sin alteraciones. Grandes vasos mediastínicos de tamaño conservado. Corazón de tamaño normal. No se observan linfonodos mediastínicos mayores de 10 mm. Cuerpo del esternón parcialmente osificado. No se observan lesiones óseas traumáticas ni destructivas esqueléticas.
Impresión: Sin hallazgos patológicos.